INFORME DE TC DE TÓRAX
DESCRIPCIÓN DE HALLAZGOS: Se obtiene contraste adecuado del tronco de la arteria pulmonar y sus ramas. No se observa imagen de trombo hasta ramas segmentarias. Cámaras cardíacas de tamaño normal. Relación VD/VI menor a 1. Placas ateromatosas calcificadas en aorta y arteria coronaria izquierda. Grandes vasos mediastínicos de trayecto y calibre normal. Árbol tráqueo-bronquial principal permeable. Nodulo del lobulo tiroideo derecho de 2 cm de diámetro, proyectandose en mediastino. Pulmones bien insuflados, sin sombras de condensación. Pequeños nodulos pulmonares bilaterales de aspecto inespecifico, menores de 4 mm de diametro. Nodulo calcificado de 4 mm de diámetro en el segmento basal lateral del lobulo inferior derecho. No se observa derrame pleural. No se observa linfonodos mediastínicos aumentados de tamaño.
IMPRESIÓN DIAGNÓSTICA: Examen negativo para TEP. Nódulo tiroídeo derecha intratorácico. Pequeños nódulos pulmonares de naturaleza indeterminada.